HALLAZGOS:
Tráquea y bronquios principales permeables. El parénquima pulmonar se observa de densidad tomográfica en general conservada, salvo por unas opacidades más bien planas, en segmentos basales del lóbulo inferior izquierdo, que probablemente correspondan a atelectasias subsegmentarias. No observo focos de condensación ni atenuación en vidrio esmerilado. Se observa un nódulo de 3 mm en el lóbulo superior derecho, cercano al plano de la cisura menor, no calcificado. No se observa derrame pleural. En el mediastino no hay adenopatías. La aorta y la arteria pulmonar son de calibre normal. Corazón de tamaño normal. No observo derrame pericárdico.

IMPRESIÓN DIAGNÓSTICA:
Bandas atelectásicas del lóbulo inferior izquierdo. Pequeño nódulo pulmonar derecho de aspecto tomográfico indeterminado.